Tomografía computada de tórax
Hallazgos: Traqueostomía. Vía aérea principal permeable. Disminución de calibre del segmento distal de la tráquea a 14 mm de diámetro transverso, en una extensión aproximada de 35 mm, con leve engrosamiento de la porción cartilaginosa de la pared. Ha aparecido moderado hidroneumotórax izquierdo, con extensión intracisural del derrame pleural. A derecha también se observa a moderado derrame pleural, con un contorno convexo en el lóbulo superior, de mayor cuantía que en examen previo. Ha disminuido de tamaño de foco de condensación nodular del segmento anterior del lóbulo superior izquierdo, pero ha aparecido otro foco de relleno alveolar periférico más caudal en el mismo segmento. Discreto engrosamiento septal liso en los lóbulos superiores. Han aparecido pequeños nódulos en vidrio esmerilado de 4 mm en el segmento lateral del lóbulo medio. Atelectasia parcial de los lóbulos inferiores. Linfonodos mediastínicos menores de 10 mm, aunque de leve mayor tamaño que en examen previo. Grandes vasos mediastínicos permeables, trombos no oclusivos excéntricos en el lumen de la vena yugular interna izquierda y en vena cava superior, descritos en estudios anteriores. Extensas calcificaciones parietales aórticas y en troncos supraaórticos. Corazón sin cambios. Se ha retirado uno de los catéteres centrales izquierdos. Alambres de esternotomía continuos, en este estudio la distancia entre los segmentos del manubrio esternal ha aumentado de 2 a 8 mm, y se ha definido una pequeña colección líquida de 23 x 15 mm en el plano muscular preesternal izquierdo adyacente. No se observa categórica osteólisis. Resto del estudio sin cambios significativos.
Impresión diagnóstica: Moderado hidroneumotórax izquierdo. Moderado derrame pleural derecho con signos de loculación. Signos de dehiscencia del segmento superior de la esternotomía media, con pequeña colección líquida muscular adyacente. Focos de condensación del lóbulo superior izquierdo. Leves signos de edema pulmonar. Estenosis traqueal distal.